Descripción de hallazgos:
Tubo de traqueostomía bien posicionado. Escasas secreciones en bronquio fuente izquierdo. Nódulo de 2 mm en el segmento anterior del lóbulo superior derecho (imagen 60) y de 3 mm en el segmento ápico posterior del lóbulo superior izquierdo (imagen 46). Ascenso del hemidiafragma izquierdo que sugiere parálisis frénica. Atelectasias subsegmentarias en ambas bases. Escaso infiltrado en vidrio esmerilado hacia el aspecto posterior de ambas bases pulmonares, que puede estar en el contexto de hipoinsulflación. Superficies pleurales y pericardio sin alteraciones. Corazón de tamaño normal. Tronco de la arteria pulmonar de calibre normal. Dilatación aneurismática de la aorta ascendente hasta 43 mm. Ateromatosis cálcica aórtica y de vasos supra aórticos. Marcapasos ubicado en pared torácica superior izquierda con electrodos en ventrículo derecho y grasa epicárdica anterior a la orejuela derecha. No se observan linfonodos mediastínicos aumentados de tamaño. Esqueleto torácico sin lesiones traumáticas ni infiltrativas evidentes.

Impresión diagnóstica:
Pequeños nódulos pulmonares, inespecíficos. Dilatación de la aorta ascendente. Ateromatosis cálcica aórtica y de vasos supra-aórticos.